Tomografía computada de tórax
Descripción de hallazgos: Árbol traqueo-bronquial principal permeable. Múltiples áreas de atenuación en vidrio esmerilado, de distribución periférica, bilaterales, difusas, algunas de ellas condensantes hacia las bases. Múltiples atelectasias subsegmentarias en ambos lóbulos inferiores. No se identifican nódulos sospechosos. Superficies pleurales y pericardio sin alteraciones. Corazón de tamaño normal. Grandes vasos mediastínicos de trayecto y calibre normales. Ateromatosis aórtica. Adenopatía paratraqueal inferior derecho de 10 mm eje corto. Esqueleto torácico sin lesiones de aspecto agresivo.
Impresión: Focos de vidrio esmerilado bilaterales sospechosos de neumonía por COVID-19. El diagnóstico diferencial incluye otras neumonías virales. Adenopatía mediastínica, inespecífica. Ateromatosis aórtica.